Tomografía computada de tórax
Antecedentes: Cáncer pulmonar. Lobectomía superior derecha. Colección persistente. Sospecha de recidiva tumoral. Se cuenta con tomografía de hace 6 días para comparar.
Descripción de hallazgos: Lobectomía superior derecha. Persiste la ocupación por contenido hipodenso de los bronquios fuente derecho y para el lóbulo medio. Condensación del lóbulo medio e inferior derecho, que muestran escaso realce heterogéneo. Leve aumento de los focos de vidrio esmerilado y engrosamiento septal en el segmento anterior del lóbulo superior izquierdo. Los restantes focos de relleno alveolar y en vidrio esmerilado del campo pulmonar izquierdo, persisten sin cambios significativos. Mayor ocupación bronquial y de las múltiples bronquiectasias del campo pulmonar derecho. La colección hidroaérea en el aspecto posterior del campo pulmonar derecho, no ha variado significativamente. Presenta paredes algo engrosadas. Engrosamiento y calcificaciones de la pleura a derecha, no identificando áreas nodulares. Ha aparecido leve derrame pleural izquierdo. Discreto engrosamiento pericárdico, sin cambios. Corazón de tamaño normal. Ateromatosis coronaria, aórtica y de troncos supraaórticos. Linfonodo periesofágico de 8 mm, sin cambios. Linfonodos paratraqueales inferiores derechos menores de 10mm. Lesión lítica en el cuerpo vertebral de T10, sin cambios. Resto del estudio sin nuevos hallazgos.
Impresión: Condensación del lóbulo medio e inferior derecho, asociado a extensa ocupación bronquial. Aumento de las opacidades en vidrio esmerilado del lóbulo superior izquierdo. Restantes focos de relleno alveolar del campo pulmonar izquierdo, sin cambios significativos. Ha aparecido leve derrame pleural izquierdo. Colección hidroaérea en el aspecto posterior del pulmón derecho, sin variación significativa. Lesión lítica en cuerpo vertebral dorsal sin cambios significativos.